Informe de TC de tórax

Descripción de hallazgos:
El árbol traqueo bronquial principal permeable. Escasas imágenes de enfisema centro lobulillar en los lóbulos superiores. Placas ateromatosas calcificadas en las paredes aórticas. Cámaras cardíacas de tamaño y configuración normal. Escasos elementos de fibrosis periférica en lóbulo inferior derecho adyacente a gruesos osteofitos de los cuerpos vertebrales dorsales. No se observa linfonodos mediastínicos aumentados de tamaño. Nódulo calcificado de 3 mm. de diámetro en el segmento medial del lóbulo medio. Nódulo calcificado de 3 mm. de diámetro en el segmento basal lateral del lóbulo inferior izquierdo.

Impresión:
Escaso enfisema pulmonar. Ateromatosis cálcica aórtica. Nódulos pulmonares calcificados de aspecto benigno.